Informe de TC de tórax

Hallazgos:
Vía aérea principal permeable. Pulmones adecuadamente insuflados, sin imágenes de condensación ni nódulos. Atelectasia subsegmentaria en el segmento basal lateral del lóbulo inferior izquierdo. Superficies pleurales y pericardio sin alteraciones. Corazón de tamaño normal. Grandes vasos mediastínicos de trayecto y calibre normales. No se observan linfonodos mediastínicos aumentados de tamaño. Esqueleto torácico sin lesiones traumáticas ni infiltrativas evidentes. Lesiones focales hipodensas en el lóbulo derecho de hasta 15 mm, inespecíficas.

Impresión:
Atelectasia en banda basal izquierda. Lesiones focales hepáticas.